TC de tórax
Hallazgos: Árbol traqueo-bronquial principal permeable. No se observa imágenes de condensación. Dos nódulos pulmonares sólidos en el lóbulo inferior izquierdo, de 5 mm subpleural en el segmento basal anteromedial y de 2 mm en segmento basal lateral. Nódulo de 3 mm en segmento lingular inferior. Pequeña banda atelectasica subsegmentaria basal izquierda. Superficies pleurales y pericardio sin alteraciones. Corazón de tamaño normal. Grandes vasos mediastínicos de trayecto y calibre normales. Placas de ateroma parietales parcialmente calcificadas en el arco aórtico y placa hipodensa en el origen de la arteria subclavia izquierda. No se observan linfonodos mediastínicos aumentados de tamaño. Esqueleto torácico sin lesiones.
Impresión diagnóstica: Nódulos pulmonares izquierdos de naturaleza indeterminada. Ateromatosis cálcica aórtica y de arteria subclavia izquierda.